HALLAZGOS:
Artefactos de movimiento respiratorio. Árbol traqueo-bronquial principal permeable. Opacidad nodular mal definida de 6 mm y nódulo de 4 mm en el lóbulo medio, sin cambios significativos (imagen 73). Atelectasias basales subsegmentarias, mayor a izquierda. Derrame pleural laminar izquierdo. Leve engrosamiento difuso y realce del pericardio, sin derrame. Corazón de tamaño normal. Grandes vasos mediastínicos de trayecto y calibre normales. No se observan linfonodos mediastínicos aumentados de tamaño. Adenopatías axilares de hasta 16 mm de diámetro mayor, sin cambios. Esqueleto torácico sin lesiones traumáticas ni infiltrativas evidentes.

IMPRESIÓN:
Leve engrosamiento difuso y realce del pericardio, sin derrame, sin cambios. Derrame pleural laminar izquierdo. Nódulos pulmonares derechos de naturaleza indeterminada, sin cambios. Adenopatías axilares sin cambios.